TC de tórax
Hallazgos: Árbol tráqueo-bronquial principal permeable. Grandes vasos mediastínicos de calibre normal. Arco bovino. Pulmones bien insuflados, sin imágenes de condensación Ambos nódulos pulmonares, vistos en examen previo en LII y LSD, no presentan cambios. Linfonodos mediastínicos de tamaño normal. Corazón de tamaño normal. En el lóbulo izquierdo del tiroides se visualiza pequeño nódulo hipodenso, presente en examen previo.
Impresión diagnóstica: Pequeños nódulos pulmonares de naturaleza indeterminada, sin cambios respecto a examen previo. Nódulo tiroideo izquierdo.